Hallazgos: Árbol traqueobronquial principal permeable. Algunos fenómenos de impactación mucosa periférica, especialmente lóbulo inferior derecho. Focos de relleno alveolar en vidrio esmerilado en el segmento basal posterior del LID. Alteración pulmonar difusa caracterizada por opacidad reticular fina intra lobulillar de distribución preferente basal periférica, sin panal. Nódulo en vidrio esmerilado de 9 mm y un nódulo calcificado de 4mm ubicados en segmento lateral del LM (imagen 152). Un tercer nódulo calcificado de 4 mm en el segmento basal anterior del LID (imagen 198) No se observa derrame pleural. Corazón de tamaño normal. Pericardio sin alteraciones. Calcificaciones de arterias coronarias. Grandes vasos de trayecto y calibre conservados. Moderadas calcificaciones parietales de vasos supraaórticos y aorta. Linfonodos mediastínicos de tamaño normal. Espondilosis dorsal. No se observa lesiones infiltrativas óseas.
Impresión: Focos de relleno alveolar e impactación mucosa bronquial de predominio en LID, en contexto aspirativo. Nódulo pulmonar en vidrio esmerilado el LM. Enfermedad pulmonar difusa con patrón de posible UIP.